INFORME DE TC DE TÓRAX
HALLAZGOS: Vía aérea principal permeable. Engrosamiento las paredes bronquiales en forma difusa, asociado algunas impactaciones mucosas segmentarias y subsegmentarias, de predominio en lóbulos inferiores. No se observa foco de condensación ni nódulos sospechosos. Pequeño nódulo calcificado en lóbulo superior derecho, benigno. Atelectasia en banda en lóbulo medio e inferior derecho, con pequeñas bronquiectasias aisladas. No se observa derrame pleural ni pericárdico. Corazón de tamaño normal. Ateromatosis coronaria. Grandes vasos mediastínicos de trayecto y calibre conservado. No se observan linfinodos mediastínicos aumentos de tamaño. Esqueleto torácico sin lesiones óseas de aspecto agresivo. Secuelas de fractura del cuarto arco costal anterior izquierdo. Disminución de la densidad hepática forma difusa.
IMPRESIÓN: Signos sugerentes de enfermedad de la vía aérea pequeña. Ateromatosis coronaria. Esteatosis hepática difusa.